Hallazgos: Examen con buena opacificación de la arteria pulmonar y sus ramas principales. No se observan defectos de llene en el árbol de la arteria pulmonar compatibles con trombos. El tronco de la arteria pulmonar mide 23 mm de diámetro. Leve aumento de tamaño de las cámaras cardiacas derechas. Relación VD-VI mayor a 1. Placas ateromatosis calcificadas de las arterias coronarias. Ateromatosis aórtica y de troncos supraaórticos. No se observan linfonodos mediastínicos mayores a 10 mm de diámetro menor. Superficies pleurales y pericardio sin alteraciones. Árbol traqueo bronquial principal permeable. Pulmones sin imágenes de condensación. Nódulo calcificado de 7 mm. en el segmento superior del lóbulo inferior derecho, benigno. Tiroides aumentada de tamaño, con algunos nódulos hipodensos a izquierda, de hasta 13 mm. Esqueleto torácico con cambios degenerativos.
Impresión diagnóstica: Examen sin evidencias de tromboembolismo pulmonar. Leve dilatación de cavidades cardiacas derechas. Ateromatosis coronaria, aortica y de troncos supraaórticos.